Tomografía computada de tórax
Hallazgos: Tráquea y bronquios principales permeables. Pequeños focos y nódulos de opacidad en vidrio esmerilado de distribución predominante peribroncovascular que comprometen ambas regiones apicales y en menor grado el segmento superior del lóbulo inferior derecho. Leve engrosamiento liso de los septos y del plano de las cisuras. No se identifican nódulos pulmonares de aspecto sospechoso. Leve derrame pleural bilateral y bandas atelectásicas subsegmentarias de los segmentos basales de ambos lóbulos inferiores. Pericardio fino, sin derrame. Grandes vasos mediastínicos de calibre normal. Como variante se observa origen conjunto del tronco arterial braquiocefálico y de la carótida común izquierda. Corazón de tamaño normal. No se observan linfonodos mediastínicos ni hiliares aumentados de tamaño. Esqueleto torácico sin lesiones de aspecto infiltrativo ni destructivo evidentes. Catéter venoso subclavio derecho, con extremo distal insinuado en aurícula derecha.
Impresión: Signos de congestión pulmonar. Los pequeños focos de opacidad en vidrio esmerilado bilaterales, si bien pudieran ser de origen congestivo, también pueden representar un proceso inflamatorio infeccioso sobreagregado inicial. Leve derrame pleural bilateral.